TC de tórax

Hallazgos:
Árbol traqueo bronquial principal permeable. Nódulo del segmento basal posterior del LID mide actualmente 9 mm (imagen 195) previamente media 7mm. Nódulo del LSD actualmente mide 9 mm (imagen 121) previamente 7 mm. Nódulo del segmento basal lateral del LII mide actualmente 6 mm (imagen 202), previamente 5 mm. Otros nódulos sin cambios significativos. No se identifica nuevos nódulos pulmonares. Corazón de tamaño normal. Grandes vasos mediastínicos permeables. Leve aumento de calibre del tronco de la arteria pulmonar hasta 29 mm. Placas de ateroma calcificadas aórtica. Pleura y pericardio sin alteraciones. Linfonodos mediastínicos e hiliares de tamaño normal. Reservorio de QMT en hemitórax superior izquierdo con su extremo distal en la confluencia de los troncos venosos braquiocefálicos.. Sin lesiones óseas torácicas infiltrativas.

Impresión:
Aumento de tamaño de nódulos pulmonares con respecto a estudio previo, según lo descrito. Ateromatosis aórtica.